Tomografía computada de tórax
Descripción de hallazgos: Árbol traqueo-bronquial principal permeable, con engrosamiento de sus paredes bronquiales. Se identifica escasa secreción traqueal que se moviliza en control post tos. Se identifica condensación - atelectasia basal izquierda. Atelectasias parciales en el lóbulo medio, língula y en el lóbulo inferior derecho. Engrosamiento septal liso de predominio en ambos lóbulos superiores. No se identifican nódulos mayores de 6 mm. Superficies pleurales y pericardio sin alteraciones. Aumento del tamaño cardíaco. Calcificaciones valvulares y en arterias coronarias. Aumento de diámetro del tronco de la arteria pulmonar, mide 32 mm. El resto de los grandes vasos mediastínicos son de trayecto y calibre normales. Ateromatosis aórtica y supra-aórtica. Algunos linfonodos hiliares calcificados. No se observan linfonodos mediastínicos aumentados de tamaño. Acuñamiento de los cuerpos vertebrales D12 y L1.
Impresión diagnóstica: Condensación - atelectasia basal izquierda. Atelectasias parciales en el lóbulo medio, língula y en el lóbulo inferior derecho. Engrosamiento septal de aspecto congestivo. Cardiomegalia. Calcificaciones valvulares. Aumento de diámetro del tronco de la arteria pulmonar que podría estar en contexto de hipertensión pulmonar. Ateromatosis aórtico-coronaria. Acuñamiento de los cuerpos vertebrales D12 y L1.